Tomografía computada de tórax

Descripción de hallazgos:
Examen limitado por artefacto de movimiento respiratorio y adquisición en espiración. Árbol traqueobronquial principal permeable. Parénquima pulmonar escasamente insuflados, en esta condiciones se reconoce múltiples focos de relleno alveolar mal delimitados en ambos campos, de predominio en lóbulos superiores. Sin lesiones cavitadas. Aumento de la densidad en vidrio esmerilado, que bien podría reflejar hipo insuflación. Derrame pleural bilateral, de leve cuantía media derecha. Derrame pericárdico leve. Aorta torácica y arteria pulmonar, de calibre normales, corazón aumentado de tamaño en forma global. No se demostró adenopatías. Vía venosa lateral derecha con extremo distal en vena cava superior. Sonda enteral por esófago torácico con extremo distal a nivel gástrico.

Impresión diagnóstica:
Patrón de relleno alveolar multifocal, que sugiere neumonía. Derrame pleural y pericárdico de escasa cuantía. Cardiomegalia.